Tomografía computada de tórax
Hallazgos: Tráquea y bronquio principal derecho con escaso contenido de partes blandas en zonas de declive. Leve neumotórax derecho, con tubo pleural en ubicación infero-medial. Moderado enfisema de las partes blandas torácicas derechas. Leve derrame pleural derecho y moderado a izquierda. El primero de densidad aumentada en la región posterior. Nódulos subpleurales pleural en el lado derecho. Condensación y atelectasia de segmentos basales posteriores izquierdos. Masa central en el lóbulo inferior derecho de 5 x 3,4 x 3,5 cm, que contacta el bronquio del segmento superior y estenosa el basal posterior. Imagen de partes blandas de aspecto infiltrativo que rodea el bronquio para el lóbulo inferior derecho. Engrosamiento peribronquial y septal de aspecto nodular en el lóbulo inferior derecho. Numerosos nódulos, de hasta 5 mm en el mismo lóbulo y en lóbulo medio. Engrosamiento septal en el lóbulo inferior izquierdo. Hay 3 nódulos sólidos de hasta 4 mm en el lóbulo superior izquierdo. Áreas de vidrio esmerilado en língula y lóbulo superior izquierdo, de naturaleza indeterminada. Adenopatías paratraqueales derechas superiores e inferiores de hasta 22 mm, prevasculares de 14 mm, subcarinales de 20 mm, hiliares izquierdas de 9 mm, retrocrural derecha de 16 mm, paracardiaca de 16 mm, yuxtadiafragmáticas bilaterales de hasta 22 mm. Grandes vasos mediastínicos de trayecto y calibre normales. Corazón de tamaño normal. Escasa cantidad de líquido pericárdico. Moderada ascitis.
Impresión diagnóstica: Ca pulmonar derecho y nódulos pulmonares bilaterales. Adenopatías mediastínicas bilaterales, hiliares izquierdas y parietales. Derrame pleural derecho leve, de aspecto hemático. Neumotórax marginal derecho. Derrame pleural izquierdo leve.